TC de tórax
Descripción de hallazgos: Aorta torácica de calibre y trayecto conservados en todos sus segmentos. La raíz aórtica mide 34 mm, la aorta ascendente 35 mm y la descendente 26 mm. No se observa disección ni hematoma intramural. Presenta algunas placas ateromatosas calcificadas parietales en arco aórtico y aorta descendente. Tronco de la arteria pulmonar de 28 mm de diámetro. No se observan defectos de llene en el árbol arterial pulmonar compatibles con trombos. Corazón de tamaño normal. Linfonodos mediastínicos de tamaño normal. Algunos subaórticos e hiliares derechos calcificados. Superficies pleurales y pericardio sin alteraciones. Árbol traqueo-bronquial principal permeable. Leve engrosamiento de las paredes bronquiales. Pulmones adecuadamente insuflados, sin imágenes de condensación ni nódulos. Bandas atelectásicas subsegmentarias bibasales. Cambios degenerativos en esqueleto torácico.
Impresión diagnóstica: Examen sin hallazgos de síndrome aórtico agudo actual. Ateromatosis aórtica calcificada. Bandas atelectásicas subsegmentarias bibasales.